Informe de TC de tórax
Hallazgos: Artefactos de movimiento. Vía aérea principal permeable. No se observa imágenes de condensación. Imágenes micronodulares en la periferia de ambos lóbulos superiores. Tenues opacidades en vidrio esmerilado bibasales, algo mayores a derecha. Nóduo pulmonar subpleural de 2 mm, en segmento apico posterior del lóbulo superior izquierdo. No se observa derrame pleural ni neumotórax. Grandes vasos mediastínícos de trayecto y calibre normales. Corazón de tamaño normal. No se observa linfonodos mediastínicos mayores de 10 mm. Linfonodos paracardiacos levemente aumentados de tamaño. Adenopatías axilares de mayor tamaño a izquierda e infraclavicular izquierda, la mayor de ellas de 18 mm.
Impresión diagnóstica: Adenopatías axilares e infraclavicular izquierda. Pequeñas adenopatías paracardiacas.